Informe de TC de tórax

Hallazgos:
Árbol traqueo - bronquial principal permeable. Bronquiectasias de aspecto arrosariado predominantemente en lóbulos superiores y medio. Engrosamiento septal y algunas áreas de retículo intralobulillar, asociado a bronquiolectasias por tracción, principalmente en língula, lóbulo medio y LID. Han disminuido significativamente las áreas en vidrio esmerilado presentes en el estudio previo. Enfisema paraseptal y centrolobulillar de predominio en lóbulos superiores, sin cambios. No se observan focos de condensación. Cambios postquirúrgicos del segmento anterior del lóbulo superior derecho. Pericardio sin alteraciones. Corazón de tamaño normal. Grandes vasos mediastínicos de trayecto y calibre normales. Adenopatías hiliares bilaterales, paratraqueales inferiores derechas, subcarinales y prevasculares, sin cambios significativos respecto a estudio previo. Esqueleto torácico sin lesiones destructivas. Pequeño nódulo tiroideo derecho de 4 mm.

Impresión:
Enfermedad pulmonar difusa fibrosante, con patrón inconsistente con UIP, con características de neumonitis por hipersensibilidad crónica, con resolución de los signos de reagudización. Adenopatías hiliares y mediastínicas, sin cambios respecto a estudio previo